Informe de TC de tórax
Hallazgos: Examen técnicamente adecuado, con buena opacificación de la arteria pulmonar y sus ramas. No se observan defectos de llene en el árbol arterial pulmonar compatibles con trombos. Tronco de la arteria pulmonar de 25 mm de diámetro. Cámaras cardiacas aumentadas de tamaño a expensas de VI, con relación VD/VI < 1. Grandes vasos mediastínicos sin alteraciones. Mínima ateromatosis cálcica aórtica. No se visualizan flap de disección ni imágenes sugerentes de úlceras penetrantes No se observan linfonodos mediastínicos aumentados de tamaño. Superficies pleurales y pericardio sin alteraciones. Árbol traqueo-bronquial principal permeable. Pulmones adecuadamente insuflados, sin imágenes de condensación ni nódulos. Esqueleto torácico sin lesiones.
Impresión: Examen sin evidencias de tromboembolismo pulmonar. Cardiomegalia global. Mínima ateromatosis cálcica de la aorta